TC de tórax
Hallazgos: Cambios postquirúrgicos a nivel de los segmentos basa anterior y lateral del lóbulo inferior derecho. Árbol tráqueo-bronquial principal permeable. Pulmones bien insuflados, sin imágenes de condensación ni nódulos. Algunas densidades reticulares subpleurales en ambos lóbulos superiores, de aspecto inespecífico. Discreto engrosamiento de las paredes bronquiales. No se observa derrame pleural. No se observa linfonodos mediastínicos aumentados de tamaño. Corazón de tamaño normal. Grandes vasos mediastínicos de trayecto y calibre normal. Calcificaciones parietales aórticas, en troncos arteriales supraaórticos y en arterias coronarias.
Impresión: Cambios postquirúrgicos en el lóbulo inferior derecho. Densidades reticulares subpleurales de lóbulos superiores de aspecto inespecífico. Ateromatosis aórtica, de vasos supraaórticos y coronarios.